Informe de TC de tórax

Hallazgos:
Gran masa mediastínica predominantemente hipovascular con realce heterogéneo que desplaza y envuelve sin infiltrar estructuras mediastínicas principales. Se extiende craneacaudal por todo el mediastino desplazando a derecha elementos vasculares y vía aérea y, colapsando gran parte del pulmón izquierdo. No genera remodelación de estructuras óseas a las que contacta. Árbol tráqueo-bronquial derecho permeable. Bronquio fuente izquierdo colapsado extrínsecamente. Aorta y troncos supraaórticos permeables , de calibre conservado, algo distendidos por masa . Arteria pulmonar y venas pulmonares izquierdas comprimidas por masa, con preservación de flujo hacia distal. Pulmón derecho desplazado hacia pared lateral ipsilateral, de características normales. No se observa condensación ni nódulos. Atelectasia lobar inferior izquierda y del segmento anterior del pulmón izquierdo . Escaso derrame pleural izquierdo. Adenopatías múltiples y extensas comprometiendo grupos supraclaviculares, mediastínicos en general, pericárdicos, periesplénicos, retroperitoneales y axilares . Corazón de tamaño normal y desplazado hacia derecha. Dos quistes tiroídeos izquierdo, el mayor de 17mm.

Impresión:
Gran masa mediastínica compleja de comportamiento expansivo-compresivo asociada a adenopatías multirregionales toráxicas y abdominales. Considerar como primer diagnóstico diferencial linfoma. Atelectasias lobar inferior y segmentaria superior izquierdas. Nódulos tiroideos izquierdos. /addendum 6/11/2012 Addendum escrito por: Addendum: En lóbulo inferior derecho se evidencian zonas hipodensas bien delimitadas que corresponden a compromiso parenquimatoso tumoral.